TC DE TÓRAX

HALLAZGOS:
Arbol traqueobronquial principal permeable. La masa del lóbulo superior derecho presenta un discreto aumento de su diámetro mayor, mide 3,7 cm (media 3,4 cm). Persiste engrosamiento peribronquial bilateral. Enfisema centroacinar y paraseptal con predominio en lóbulos superiores, sin cambios. Linfonodos paratraqueales y en ventana aorto pulmonar, menores a 10 mm. sin variaciones. No se observa derrame pleural. No se observa lesiones óseas. Aorta y arteria pulmonar de calibre normal. Corazón de tamaño normal.

IMPRESIÓN:
Control de neoplasia pulmonar, con discreto aumento de tamaño respecto a examen anterior.